Hallazgos:
Árbol traqueo-bronquial principal permeable. Pulmones adecuadamente insuflados. No se identifican focos de condensación ni nódulos sospechosos. Atelectasias subsegmentarias en segmentos basales de ambos lóbulos inferiores. Mínimo reticulado subpleural en áreas de declive que desaparece parcialmente en prono. Superficies pleurales y pericardio sin alteraciones. Corazón de tamaño normal. Ateromatosis coronaria. Grandes vasos mediastínicos de trayecto y calibre conservado. Ateromatosis del arco y segmento descendente de la aorta y vasos supraaórticos. No se identifican linfonodos mediastínicos aumentado de tamaño. Esqueleto torácico sin lesiones óseas de aspecto agresivo. Nódulos tiroideos hipodensos.

Impresión:
Examen sin evidencia de diseminación torácica. Ateromatosis aorto-coronaria. Nódulos tiroideos.